HALLAZGOS: Árbol traqueo-bronquial permeable. Pulmones adecuadamente insuflados, sin imágenes de condensación ni nódulos. Patrón intersticial reticular fino en segmento apical del lóbulo superior derecho y periférico subpleural del mismo lóbulo, con algunas imágenes de bronquiolectasias por tracción. Dos pequeños nódulos calcificados de hasta 3 mm. Superficies pleurales y pericardio sin alteraciones. Corazón de tamaño normal. Grandes vasos mediastínicos de trayecto y calibre normales. Ateromatosis cálcica de la aorta. Adenopatía mediastino superior derecha aumentada de 13 mm. Esqueleto torácico sin lesiones de aspecto agresivo.
IMPRESIÓN DIAGNÓSTICA: Adenopatía de mediastino superior derecho. Imagenes compatibles con secuelas de neumonitis actinica apicales derechas.